TC DE TÓRAX
DESCRIPCIÓN DE HALLAZGOS: Examen con importante artefacto por movimiento respiratorio, que disminuye la calidad de imagen. Árbol traqueo-bronquial principal. Secreciones traqueales. Bronquiectasias cilíndricas y varicosas en lóbulo medio y en língula, algunas de ellas con tapones mucosos y nódulos centrolobulillares en el parénquima de dichos lóbulos. En el lóbulo medio, varios de estos tapones mucosos en las bronquiectasias son hiperdensos. Hipodensidad del parénquima de lóbulo medio y língula, con disminución de calibre de las estructuras vasculares. No se identifica focos de condensación ni nódulos pulmonares sospechosos. Superficies pleurales y pericardio sin alteraciones. No se identifica linfonodos mediastínicos e hiliares mayores de 10 mm. Grandes vasos mediastínicos de trayecto y calibre normal. Corazón de tamaño normal. Esqueleto torácico sin lesiones traumáticas ni destructivas. Hernia hiatal por deslizamiento.
IMPRESIÓN DIAGNÓSTICA: Bronquiectasias y signos de bronquiolitis constrictiva en lóbulo medio y língula. La presencia de tapones mucosos hiperdensos plantea la posibilidad de colonización fúngica (aspergilosis broncopulmonar alérgica).